TC de tórax
Hallazgos: Artefacto de movimiento respiratorio y por endurecimiento del haz, que disminuye la calidad de imagen. Árbol traqueobronquial principal permeable. Tubo traqueal con extremo distal a 30 mm de la carina. Focos de vidrio esmerilado bilaterales de predominio peribroncovascular que evidencian leve menor extensión en todos los lóbulos y con significativa menor densidad de los focos de relleno alveolar. Atelectasia casi completa del lóbulo inferior izquierdo y atelectasia en banda en el segmento basal posterior del lóbulo inferior derecho. Resolución de derrame pleural derecho y disminución de derrame pleural izquierdo, actualmente laminar. Grandes vasos mediastínicos de calibre normal. Corazón de tamaño normal, sin derrame pericárdico. No han aparecido linfonodos mediastínicos. Catéteres venosos yugulares derechos con extremos distales en vena cava superior y en aurícula derecha. Catéter venoso izquierdo con extremo distal en aurícula derecha. Sonda enteral avanzada bajo el diafragma. Rasgos de fracturas costales anteriores sin cambios. En las porciones visibles del abdomen se observa ascitis.
Impresión: Control de neumonía multifocal, con menor extensión y densidad de los focos de relleno alveolar. Atelectasia casi completa del LII. Disminución del derrame pleural bilateral, actualmente laminar a izquierda. Resto del estudio sin cambios.